HALLAZGOS: Disminución de los volúmenes pulmonares. La tráquea presenta secreción mucosa en el lumen, la cual se moviliza en prono. Enfisema pulmonar centrolobulillar en las regiones superiores. Opacidades reticulares bilaterales de distribución periférica y predominio basal, asociado a áreas en panal, bronquiectasias y bronquiolectasias por tracción, compatibles con patrón de neumonía intersticial usual. No se observan focos de condensación ni nódulos sospechosos. No se observa derrame pleural ni neumotórax. Corazón de tamaño normal. No se observa derrame pericárdico. Grandes vasos mediastínicos de trayecto conservado. El tronco de la arteria pulmonar mide 29 mm. Ateromatosis calcificada del arco aórtico y aorta descendente. Adenopatías mediastínicas, las mayores miden 13 mm, en el eje corto, de predominio subcarinal, paratarqueal inferior derecho y subaórtico, de aspecto reactivo. Espondilosis dorsal. No se observan lesiones óseas de aspecto agresivo.
IMPRESIÓN DIAGNÓSTICA: Enfermedad pulmonar intersticial con patrón de neumonía intersticial usual (UIP) Enfisema pulmonar.